Tomografía computada de tórax

Hallazgos:
Árbol traqueo-bronquial principal permeable. Ha aparecido leve derrame pleural izquierdo asociado a atelectasias subsegmentaria de los segmentos basales del lóbulo inferior. No se observa focos de condensación. No han aparecido nódulos sospechosos. Linfonodo intrapulmonar adherido a la cisura izquierda, sin cambios. Corazón de tamaño normal. No se observa derrame pericárdico significativo. Grandes vasos mediastínicos permeables, de trayecto y calibre normales. Leve ateromatosis cálcica aórtica. No se observa adenopatías mediastínicas, hiliares ni axilares. Bocio tiroideo nodular con prolongación del lóbulo tiroideo izquierdo hacia el mediastino superior, determinando leve impronta de la tráquea superior a este nivel y que no ha variado significativamente. Lesión de estirpe lipomatosa en el espesor del músculo pectoral mayor izquierdo, sin cambios. No se observa lesiones óseas infiltrativas evidentes en el esqueleto torácico. Lesiones con el aspecto de nódulos de Schmörl en columna dorsal, sin cambios. Esófago de calibre conservado, con medio de contraste intraluminal, sin evidencia de extravasación en su porción torácica.

Impresión:
Derrame pleural leve izquierdo asociado a atelectasias subsegmentarias basales. Resto sin cambios significativos.